Tomografía computada de tórax

Descripción de hallazgos:
Arteria pulmonar de calibre normal, mide 24 mm a nivel del tronco, adecuadamente contrastada (440 UH). No se observan defectos de llene sugerentes de tromboembolismo pulmonar. Aorta permeable, de calibre normal con algunas placas calcificadas a nivel del arco. Corazón de tamaño conservado. Se observan burbujas de gas en mediastino. Aumento difuso de densidad, con densidad de partes blandas en mediastino, principalmente paratraqueal inferior y subcarinal. Tráquea y bronquios principales permeables. Persiste compromiso pulmonar bilateral caracterizado por engrosamiento septal, retículo intralobulillar y áreas en vidrio esmerilado, con opacidades confluentes que forman imágenes nodulares, la de mayor tamaño de 16 mm en la língula izquierda, en ubicación subpleural. No se observa derrame pleural ni neumotorax.

Impresión:
Examen negativo para tromboembolismo pulmonar. Leve neumomediastino. Persiste sin variaciones compromiso pulmonar intersticial bilateral.